Informe de TC de tórax
Descripción de hallazgos: Arbol traqueo-bronquial principal permeable. Pequeño nodulo de 2 mm en el segmento lateral del lóbulo medio (imagen 153), posiblemente tapón mucoso de bronquio subsegmentario y otro paracisural de 2 mm (imagen 150) posiblemente linfonodo intrapulmonar Superficies pleurales y pericárdicas sin alteraciones. No hay derrame pleural. Grandes vasos mediastínicos son de tamaño y calibre conservado. Corazón de tamaño normal. Linfonodo mediastínico de tamaño conservado. Incipiente espondilosis dorsal.
Impresión diagnóstica: Dos pequeños nodulos pulmonares de naturaleza indeterminada.